Informe de TC de tórax

Hallazgos:
Insuflación pulmonar adecuada. Nódulo paracisural de 5 mm. de diámetro en el segmento anterior del lóbulo superior derecho. Nódulo paracisural de 3 mm. de diámetro en el segmento lingular inferior. Nódulo subpleural de 4 mm. de diámetro en el segmento basal lateral del lóbulo inferior izquierdo. Nódulo subpleural de 4 mm. de diámetro en el segmento medial del lóbulo medio. Nódulo de 3 mm. de diámetro en el segmento basal posterior del lóbulo inferior derecho. Nodulo de 4 mm en el segmento basal anterior del lobulo inferior derecho El árbol tráqueo bronquial principal se observa permeable. Las estructuras vasculares mediastínicas no presentan alteraciones. No se observa linfonodos mediastínicos aumentados de tamaño. Corazón de tamaño normal.

Impresión:
Pequeños nódulos pulmonares de naturaleza indeterminada. Aquellos subpleurales y paracisurales posiblemente corresponden a linfonodos intrapulmonares.